TC de tórax

Hallazgos:
Árbol traqueobronquial principal permeable. No se observa focos de condensación ni nódulos pulmonares sospechosos. Pequeños nódulos calcificados bilaterales, benignos, el mayor de 3 mm en segmento anterior del lóbulo superior derecho (imagen 135). Leve enfisema paraseptal y centroacinar. Finas bandas atelectásicas bibasales, en el lóbulo medio y língula. Superficie pleural y pericardio sin alteraciones. Grandes vasos mediastínicos de calibre y trayecto conservado. Corazón de tamaño normal. No se identifica linfonodos mediastínicos aumentados de tamaño. Esqueleto torácico sin evidencia de lesión traumática ni infiltrativa. Nódulo hiperdenso bien delimitado de 6 mm cortical renal izquierdo, que puede corresponder a quiste con contenido.

Impresión diagnóstica:
Leve enfisema pulmonar.